TC de tórax

Hallazgos:
Examen técnicamente adecuado, con buena opacificación de la arteria pulmonar y sus ramas. No se observan defectos de llene en el árbol arterial pulmonar compatibles con trombos. Tronco de la arteria pulmonar de 28 mm de diámetro. Cámaras cardiacas de tamaño conservado, con relación VD/VI < 1. Grandes vasos mediastínicos sin alteraciones. Aorta ascendente mide 31 mm y aorta descendente de 25 mm de diámetro. No se observan formaciones aneurismáticas ni flaps de disección No se observan linfonodos mediastínicos aumentados de tamaño. Superficies pleurales y pericardio sin alteraciones. Árbol traqueo-bronquial principal permeable. Pulmones adecuadamente insuflados, sin imágenes de condensación ni nódulos. Esqueleto torácico sin lesiones traumáticas ni infiltrativas evidentes. Imágenes hipodensas con calcificaciones periféricas gruesas en ambos lóbulos tiroideos

Impresión diagnóstica:
Examen sin evidencias de tromboembolismo pulmonar. Imágenes nódulos hipodensas parcialmente calcificados en ambos lóbulos pulmonares.